ANTECEDENTES: Sospecha de hematoma retroperitoneal, descartar tromboembolismo pulmonar. Cirugía de revascularización miocárdica.
HALLAZGOS: Adecuado contraste de la arteria pulmonar y sus ramas. Dilatación y defectos de llene en las ramas para los segmentos basales posterior y lateral del lóbulo inferior derecho, apical del lóbulo superior derecho, anterior del lóbulo superior izquierdo, basales del lóbulo inferior izquierdo, con extensión a ramas subsegmentarias y rama subsegmentaria lateral del lóbulo medio compatibles con trombos. Tronco arterial pulmonar de calibre normal. Corazón de tamaño conservado, leve derrame pericárdico. Calcificaciones en arterias coronarias y signos de revascularización miocárdica. Stent en arteria circunfleja y en tronco coronario izquierdo, este último protruye al lumen de la raíz aórtica en aproximadamente 6 mm, en este estudio no gatillado. Aorta torácica de calibre normal, permeable, con placas de ateroma parcialmente calcificadas parietales en el arco. Pequeña imagen hipodensa en el lumen la aorta a nivel de la unión de la zona ascendente con el arco, posiblemente en relación al sitio de canulación. No se observa adenopatías. No se identifica colecciones mediastínicas. Aumento de densidad del tejido adiposo del mediastino anterior, con algunas burbujas de gas, en contexto postquirúrgico. Leve derrame pleural derecho y moderado izquierdo. Neumotórax laminar bilateral. Vía aérea principal permeable. Tubo traqueal a 47 mm de la carina. Atelectasia parcial de los lóbulos inferiores. Catéter yugular derecho con extremo distal en vena cava superior. Sonda enteral avanzada a abdomen. No se observa lesiones óseas infiltrativas. Esternotomía bien alineada, sin dehiscencia ni mal alineamiento. Drenajes pleurales y mediastínico subxifoideos. Mínimo enfisema de partes blandas cervicotorácico anterior.
IMPRESIÓN: Tromboembolismo pulmonar segmentario y subsegmentario bilateral, sin signos de sobrecarga ventricular derecha. Leve derrame pericárdico. Cambios de aspecto postquirúrgico mediastínicos. Derrame pleural bilateral mayor a izquierda. Neumotórax laminar bilateral.